Tomografía computada de tórax

Antecedentes:
Obs. neo oculto.

Descripción de hallazgos:
Tráquea y bronquios de calibre normal, permeable. Banda atelectásica subsegmentaria en lóbulo medio y segmentos basales del ambos lóbulos inferiores mayor a izquierda. Cisura menor izquierda como variante la normalidad. Granuloma calcificado de 3 mm lóbulo superior derecho. Linfonodo triangular en lóbulo medio. No se identifican lesiones nodulares pulmonares ni áreas de condensación. Superficies pleurales normales. Corazón de tamaño normal. Calcificaciones en arterias coronarias. Arteria pulmonar de calibre conservado. Aorta de calibre y trayecto normales, con placas de ateroma calcificadas en la pared. Vena cava superior y tronco vasculares supraaórticos sin lesiones. No se identifican adenopatías en mediastino ni axilares. Nódulo en tejido celular subcutáneo de 18 mm parcialmente calcificado dorsal derecho. No se identifican lesiones de carácter destructivo. Leves cambios degenerativos de la columna dorsal. Quiste cortical simple renal izquierdo.

Impresión:
Examen sin hallazgos sugerentes enfermedad neoplásica en el tórax. Leve ateromatosis aortocoronaria. Nódulo en tejido tercio cutáneo dorsal derecha ¿quiste epidérmico?